TC DE TÓRAX
HALLAZGOS: Árbol tráqueo - bronquial principal permeable. No se observa imágenes de condensación ni nódulos sospechosos. Superficies pleurales y pericardio sin alteraciones. No se observa derrame. Corazón de tamaño normal. Grandes vasos mediastínicos de trayecto y calibre normal. Calcificaciones en el plano valvular aórtico. Ateromatosis calcificada de arco aórtico, aorta descendente, troncos supraaórticos y arterias coronarias. En particular, no se observa placas calcificadas en aorta ascendente. No se observa linfonodos mediastínicos aumentados de tamaño. No se observa lesiones óseas destructivas en esqueleto torácico. En cortes superiores de abdomen, se identifican múltiples cálculos en vesícula biliar.
IMPRESIÓN DIAGNÓSTICA: Ateromatosis aórtica calcificada, de troncos supraaórticos y arterias coronarias. Colelitiasis.